Hallazgos:
Árbol traqueo-bronquial principal permeable. No se observa imágenes de condensación. Densidades de pleuro apicales bilaterales y bronquiectasia focal en segmento anterior del lóbulo superior derecho, de aspecto residual. Nódulo subpleural de 5 mm en segmento basal lateral del lóbulo inferior derecho (imagen 174). Nódulo calcificado de 3 mm en el lóbulo inferior izquierdo, benigno. Superficies pleurales y el pericardio sin alteraciones. Corazón de tamaño normal. Grandes vasos mediastínicos de trayecto y calibre normales. Placas cálcicas aisladas en aorta y vasos supraaórticos. No se observa linfonodos mediastínicos, aumentado de tamaño. Esqueleto torácico sin lesiones traumáticas ni destructivas.

Impresión:
Densidades pleuroapicales bilaterales y bronquiectasia focal del lóbulo superior derecho, de aspecto residual. Nódulo pulmonar derecho, inespecífico.